Informe de TC de tórax
Descripción de hallazgos: Condensación basal posterior derecha con broncograma aéreo en su interior. Leve derrame pleural izquierdo. Condensación del lóbulo inferior izquierdo asociado a disminución de volumen. En el resto del parénquima pulmonar no se observan alteraciones. Grandes vasos de configuración y calibre normal. Linfonodos hiliares y mediastínicos de tamaño conservado.
Impresión diagnóstica: Derrame pleural izquierdo. Condensación en ambos lóbulos inferiores mayor a izquierda.